Hallazgos: Árbol traqueo-bronquial principal permeable. Opacidades en vidrio esmerilado de distribución periférica y peribroncovascular, que comprometen todos los lóbulos pulmonares, más acentuado hacia las bases y la língula. Focos de condensación en el aspecto posterior de ambos lóbulos inferiores y algunas bandas parenquimatosas subpleurales. Superficies pleurales y pericardio sin alteraciones. Corazón de tamaño normal. Grandes vasos mediastínicos de trayecto y calibre normales. No se observan linfonodos mediastínicos mayores a 10 mm. Esqueleto torácico sin lesiones traumáticas ni de aspecto erosivo..
Impresión diagnóstica: Hallazgos altamente sugerentes de neumonía por COVID-19